TC de tórax

Hallazgos:
Vía aérea principal permeable. Pulmones adecuadamente insuflados sin imágenes de condensación ni de nódulos sospechosos. Enfisema paraseptal sustancial y centrolobulillar en trazas. Superficies pleurales y pericardio sin alteraciones. Grandes vasos mediastínicos de calibre conservado. Corazón de tamaño normal. No se observan linfonodos mediastínicos aumentado de tamaño. No se observan lesiones óseas destructivas en el esqueleto torácico.

Impresión:
Sin evidencia de diseminación en tórax. Enfisema pulmonar leve.